Hallazgos:
Árbol traqueo-bronquial principal permeable. No se observa foco de condensación ni nódulos pulmonares sospechosos. No se observa derrame pleural ni pericárdico. Corazón de tamaño normal. Timo aumentado de tamaño y densidad, homogéneo. Grandes vasos mediastínicos de calibre conservados. Reservorio de quimioterapia en región infraclavicular derecha con extremo distal de catéter en unión cavo-atrial. No se observan linfonodos mediastínicos mayores de 10 mm. Esqueleto torácico sin lesiones óseas destructivas.

Impresión:
Examen sin evidencia de diseminación torácica. Hiperplasia timica.